TOMOGRAFÍA COMPUTADA DE TÓRAX

HALLAZGOS:
Examen limitado por artefacto de movimiento del paciente y toma de examen en espiración. Tráquea y bronquios principales permeables. Se identifica una condensación asociada a atelectasia del lóbulo inferior izquierdo. Hay otras opacidades lineales de origen atelectásico en campo pulmonar derecho, algo más representadas hacia la base. A pesar de la presencia de artefacto de movimiento y de adquisición en espiración, impresiona existir aumento difuso de la atenuación en vidrio esmerilado en lóbulo superior derecho que pudiera estar en contexto de edema pulmonar. No se observa evidencias de laceración del parénquima pulmonar. Leve derrame pleural a izquierda. No se identifica linfonodos mediastínicos mayores de 10 mm de diámetro. Corazón de tamaño conservado. No se identifica derrame pericárdico. Aorta y ramas principales de calibre conservado. Tubo endotraqueal con su extremo distal a 4 cm de la carina. Sonda enteral con su extremo distal en antro gástrico. No se observa neumotórax. No se identifican lesiones óseas traumáticas en este estudio.

IMPRESIÓN:
Aumento difuso de atenuación del parénquima pulmonar del lóbulo superior derecho que presenta difícil interpretación, pero pudiera corresponder a edema pulmonar. Condensación del lóbulo inferior izquierdo asociado a atelectasia del mismo lóbulo.